TC de tórax
Descripción de hallazgos: Árbol tráqueo-bronquial principal de calibre normal y permeable. Pulmones bien insuflados, sin condensación. Nódulo de 3 mm en el segmento anteromedial del LII. No hay derrame pleural ni neumotórax. Aorta toráxica, troncos arteriales supra aorticos y arteria pulmonar de calibre normales y permeables. Corazón de tamaño normal, sin derrame pericardico. No se observa linfonodos mediastínicos mayores a 10 mm.
Impresión: Pequeño nódulo pulmonar izquierdo de naturaleza indeterminada. Resto del examen sin hallazgos patologicos.